Descripción de hallazgos: Artefacto por movimiento respiratorio. Vía aérea principal permeable. Tubo traqueal a 9 mm de la carina. Extensos focos de condensación que comprometen la totalidad del pulmón izquierdo y dos tercios del pulmón derecho, con algunas áreas de densidad heterogénea y rodeados de vidrio esmerilado. Engrosamiento septal liso en las regiones no condensadas del pulmón derecho. No se observa derrame pleural ni neumotórax. El tronco arterial pulmonar mide 31 mm. Aorta torácica de calibre normal. Corazón de tamaño normal, no se observa derrame pericárdico. Linfonodos mediastínicos de hasta 11 mm. Catéter yugular derecho con extremo distal en vena braquiocefálica derecha y catéter epicutáneo izquierdo con extremo insinuado en aurícula derecha. Sonda enteral avanzada a abdomen. Sin lesiones óseas de carácter agresivo. Nódulos calcificados pulmonares bilaterales, benignos.
Impresión: Extensas condensaciones bilaterales. Signos de edema pulmonar.